Informe de TC de tórax
Hallazgos: Semiluna hiperdensa en arco aórtico posterior a la emergencia de la subclavia izquierda, que incluye el segmento proximal está última, con extensión a la aorta descendente y abdomen en su porción distal a la emergencia de las arterias renales, compatible con hematoma intramural, no presenta signos de sangrado activo ni evidencia de ulceraciones en la superficie vascular. El hematoma presenta un espesor máximo de 11 mm. La aorta ascendente tiene un diámetro máximo de 38 mm, el arco aórtico de 33 mm y la aorta descendente de 22 mm. No se observa flap de disección. Los troncos supraaórticos se encuentran permeables, sin hematoma. No se observan defectos de llene en el árbol arterial pulmonar compatibles con trombos. Tronco de la arteria pulmonar de 26 mm de diámetro. Cámaras cardiacas de tamaño conservado, con relación VD/VI < 1. Se identifica un engrosamiento parietal asimétrico semilunar, espontaneamente denso, que compromete el arco aórtico posterior a la emergencia de la subclavia izquierda, incluido el segmento proximal de esta última, la aorta descendente y la aorta abdominal hasta la bifurcación de las arterias renales, impresiona presentar realce en las fases contrastadas, sin evidentes cambios inflamatorios circundantes. El resto de los vasos mediastínicos presenta trayecto y calibre habituales. Leve ateromatosis calcificada aórtica. Superficies pleurales y pericardio sin alteraciones. Árbol traqueo-bronquial principal permeable. Pulmones sin imágenes de condensación ni nódulos sospechosos. Atelectasia subsegmentaria en la língula y pequeñas bandas atelectásicas bibasales. Espondilosis dorsal multisegmentaria.
Impresión: Hallazgos compatibles con hematoma intramural aórtico Stanford B, con los caracteres descritos. Leve ateromatosis aórtica.